INFORME DE TC DE TÓRAX

HALLAZGOS:
Árbol traqueo-bronquial principal permeable. Reservorio de quimioterapia derecho con su extremo distal en vena cava superior. Pulmones adecuadamente insuflados, sin imágenes de condensación ni nódulos. No se observa derrame pleural. Superficie pleural sin alteraciones. Superficie del pericardio sin alteraciones. Corazón de tamaño normal. Grandes vasos mediastínicos de trayecto y calibre normales. No se observa linfonodos mediastínicos aumentados de tamaño. Esqueleto torácico sin lesiones. Espondilosis dorsal leve.

IMPRESIÓN DIAGNÓSTICA:
Examen sin hallazgos de diseminación.